TOMOGRAFÍA COMPUTADA DE TÓRAX

HALLAZGOS:
Aorta torácica de trayecto tortuoso y de calibre aumentado a nivel de la aorta ascendente. No se identifica signos de disección, estenosis, hematomas ni otras dilataciones aneurismáticas. Placas ateromatosas calcificadas en el tronco braquiocefálico, arco aórtico y en aorta descendente. Medidas de la aorta: -Anillo valvular aórtico: 28 mm. -Porción sinusal: 48 mm. -Unión sino-tubular: 42 mm -Aorta ascendente proximal: 44 mm. -Aorta descendente: 29 mm. Válvula aórtica tricúspide, con calcificaciones en los velos, con adecuado cierre. Tronco de la arteria pulmonar de 26 mm de diámetro. Dilatación de las aurículas. Hipertrofia ventricular izquierda. Ateromatosis calcificada de ambas arterias coronarias. No se reconoce derrame pericárdico. No se observan adenopatías hiliares ni mediastínicas. No se identifica derrame pleural. Árbol tráqueo-bronquial principal permeable. Bronquiectasias cilíndricas en segmentos basales del lóbulo inferior derecho. Nódulo sólido periférico de 6 mm en el segmento lateral del lóbulo medio, de morfología triangular. (Serie 2, imagen 215). Otro nódulo sólido periférico de 7mm en el segmento basal lateral (serie 2, imagen 261). No se identifica imágenes de condensación. Atelectasias subsegmentarias apicales derechas, en el lóbulo medio y en ambos lóbulos inferiores. Esqueleto torácico sin lesiones. Espondilosis dorsal. Hígado con prominencia segmento lateral del lóbulo izquierdo y del caudado, de contornos levemente ondulados y leve ensanchamiento cisural.

IMPRESIÓN DIAGNÓSTICA:
Dilatación aneurismática de la aorta ascendente, sin imágenes sugerentes de disección. Valvulopatía aórtica degenerativa. Cardiomegalia. Hipertrofia ventricular izquierda. Ateromatosis calcificada aórtica y de vasos coronarios. Nódulos pulmonares bilaterales inespecíficos. Signos de daño hepático crónico.